TC de tórax
Hallazgos: Árbol traqueo-bronquial principal permeable. Pulmones adecuadamente insuflados, sin imágenes de condensación. Múltiples opacidades pulmonares parenquimatosas mal delimitadas, sólidas y en vidrio esmerilado, no evidentes en estudio previo, y probablemente de naturaleza inflamatoria que infecciosa, aunque alguna y un aspecto nodular, a modo de ejemplo una opacidad del lóbulo superior izquierdo de 8 mm (imagen 122). Material de sutura en la periferia de los segmentos superiores de los lóbulos inferiores, asociado a algunas opacidades de aspecto residual, sin cambios significativos. No se identifica derrame pleural. Corazón de tamaño normal. Ateromatosis de arterias coronarias. Pericardio sin alteraciones. Grandes vasos mediastínicos de trayecto y calibre normales. Ateromatosis aórtica y de troncos supra aórticos. No se observan linfonodos mediastínicos aumentados de tamaño. Pequeños linfonodos mediastínicos calcificados, sin cambios. Fracturas antiguas costales anteriores bilaterales y cambios degenerativos de la columna dorsal, sin cambios.
Impresión: Opacidades pulmonares bilaterales mal delimitadas, probablemente de naturaleza inflamatoria, se sugiere controlar (tomografía en 2 a 3 meses). Ateromatosis aorto-coronaria y de troncos supraaórticos. Resto sin cambios.